TC de tórax

Hallazgos:
Vía aérea principal permeable. Opacidades en vidrio esmerilado mal definidas del lóbulo superior derecho y del segmento superior del lóbulo inferior derecho, sin cambios respecto a estudio previo. Nódulo sólido periférico del segmento lateral del lóbulo medio de 5 mm, sin cambios. No se han agregado nuevos nódulos. No se observa derrame pleural. Corazón de tamaño normal. Calcificaciones de las arterias coronarias. Grandes vasos mediastínicos de trayecto y calibre normal. Calcificaciones parietales de la aorta. Dos adenopatías paracardíacas derechas de hasta 7 mm y una de la cadena mamaria interna izquierda de 4 mm, sin cambios respecto a estudio previo. Mamas densas, con calcificaciones bilaterales. Fractura por acuñamiento cuerpo vertebral de T12, sin cambios. Fractura antigua del aspecto lateral de la clavícula izquierda ya conocida, presenta consolidación parcial. Fracturas antiguas de arcos costales anteriores bilaterales. Cambios degenerativos de la columna.

Impresión:
Opacidades en vidrio esmerilado pulmonares derechas y nódulo del lóbulo medio, sin cambios. Ateromatosis aortocoronaria. Adenopatías paracardiacas derechas y de la cadena mamaria interna izquierda, sin cambios.